Informe de TC de tórax

Hallazgos:
Árbol traqueo-bronquial principal permeable. Pulmones adecuadamente insuflados, sin imágenes de condensación ni nódulos mayores a 2 mm. Superficies pleurales y pericardio sin alteraciones. Corazón de tamaño normal. Grandes vasos mediastínicos de trayecto y calibre normales. No se observan linfonodos mediastínicos aumentados de tamaño. Esqueleto torácico sin lesiones. Trombosis venosa que se extiende desde la confluencia yugulo subclavia izquierda, sin compromiso de la vena yugular, hacia distal se evidencia trombosis subclavia, axilar y braquial. Tromboflebitis de la basílica ipsilateral.

Impresión:
Signos sugerentes de Trombosis venosa desde la confluencia yugulo subclavia izquierda a distal y tromboflebitis de vena basílica ipsilateral. Para una adecuada caracterizacion sugiere doppler.